Hallazgos: Válvula aórtica tricúspide, con importante esclerosis valvular calcificada, score de Agatston medido en 3154 UH. Anillo valvular: Evidencia calcificación leve posterior (grado 1) que protruye discretamente, incluida dentro de las mediciones del anillo. Perímetro 81 mm Área 5,1 cm². Diámetro eje largo 27 mm. Diámetro eje corto 23 mm. Diámetro medio 25 mm. La distancia del anillo a la arteria coronaria izquierda es de 8,5 mm mm y a la coronaria derecha de 15 mm. La distancia a la unión sino tubular de 20 mm. Seno de Valsalva 32 x 33 x 31 mm. Unión sino tubular 30 x 31mm. Aorta tubular ascendente 35 x 37mm. Aorta ascendente distal 31 x 33 mm. No se observan calcificaciones en la aorta ascendente (Grado 0) Mejor proyección de trabajo LAO 1, CRAN 6. Arco aórtico de calibre normal, de 27 mm de diámetro con ateromatosis mixta. Calcificación grado 1. Istmo aórtico de 23 mm. Adecuada emergencia de tronco vasculares supraaórticos. Diámetro mínimo de la aorta descendente de 23 mm con calcificación grado 1, no elongada. Arteria subclavia derecha de 7,4 x 6,5 mm. Arteria subclavia izquierda de 6,2 x 6,3 mm. Aorta abdominal: De calibre normal, con diámetro mínimo de 19 mm, no elongada, grado 1 de calcificación. Arterias renales de calibre normal, con ateromatosis cálcica en segmentos proximales que no determina estenosis significativa. Origen inferior de la arteria renal izquierda como variante la normalidad. Arteria polar superior izquierda. Eje ilio- femoral: Derecha: Ilíaca común: Diámetro mínimo de 6,8mm, no elongada, grado calcificación 1. Ilíaca externa: Diámetro mínimo 7,1mm, elongación grado 1. Grado calcificación 0. Femoral común. Diámetro mínimo 7,9mm, no elongada. Grado calcificación 0. Izquierda. Ilíaca común: Pequeño flap de disección de 14 mm de extensión con lumen permeable. No compromete otro territorio vascular. Diámetro mínimo lumen verdadero 5,8 mm. Grado calcificación 1. Elongación grado 1. Ilíaca externa: Diámetro mínimo 9, 6 mm. Grado de calcificación 0. Tortuosidad grado 1. Femoral común. Diámetro mínimo 9,3. No elongada. Grado calcificación 0. Arteria pulmonar de 25 mm. Dilatación de la arteria pulmonar derecha de 29 mm. Corazón con hipertrofia concéntrica ventricular izquierda, con 14 mm de espesor septal. Leve dilatación auricular izquierda con área medida aproximada de 32 cm2. Marcapaso con electrodo en VD. Leve dilatación ventricular derecha. Linfonodos calcificados en mediastino y ambos hilios pulmonares. Ateromatosis coronaria , no observo lesiones obstructivas proximales. Quiste de la cortical renal. Nódulo suprarrenal izquierdo de 16 mm. Importantes cambios degenerativos del esqueleto axial.
Impresión: Importante válvuloesclerosis aórtica. Distancia de ostium de coronaria izquierda al plano valvular de 8,5 mm, aunque con seno de Valsalva de buena profundidad Ateromatosis aorto ilíaco bilateral. Accesos vasculares iliofemorales de amplitud suficiente Pequeño flap de disección ilíaco común izquierdo. Cardiomegalia con hipertrofia ventricular izquierda.